INFORME DE TC DE TÓRAX
HALLAZGOS: Traquea y bronquios principales permeables. Campos pulmonares bien expandidos . No hay condensaciones. Fenómenos cicatriciales en ambas bases pulmonares. No se observa derrame pleural. Adenopatias de hasta 2 cm. Corazón de tamaño normal. No hay derrame pericardio . Arterias pulmonares sin defectos de llenamiento.
IMPRESIÓN: Examen negativo para TEP.